Descripción de hallazgos: Árbol tráqueo-bronquial principal permeable. No se observan condensaciones ni nódulos sospechosos. Escasas bulas subpleurales en lóbulos superiores. Grandes vasos mediastínicos de trayecto y calibre normal. Aorta torácica presenta moderada cantidad de placas ateromatosas parcialmente calcificadas en el arco y segmento descendente. No se observa derrame pleural. Pericardio sin alteraciones. No se identifican linfonodos mediastínicos aumentados de tamaño. Corazón de tamaño normal. Esqueleto torácico sin lesiones infiltrativas evidentes. Leves cambios degenerativos en columna dorsal. Nódulo tiroideo derecho, sin cambios.
Impresión: Estudio sin evidencia de diseminación torácica de primario conocido. Ateromatosis aórtica. Nódulo tiroideo derecho.